Tomografía computada de tórax

ANTECEDENTES CLINICOS: Seguimiento de cáncer testicular. Se compara con estudio previo del 27/05/2017. Árbol traqueo-bronquial principal permeable. Pulmones sin imágenes sugerentes de condensación ni nódulos sospechosos. Superficies pleurales y pericardio sin alteraciones. Corazón de tamaño normal. Grandes vasos mediastínicos de trayecto y calibre normales. No se observa linfonodos mediastínicos aumentados de tamaño. Esqueleto torácico sin lesiones traumáticas ni destructivas. Reservorio quimioterapia en región pectoral derecha con extremo distal del catéter en ventrículo derecho.

Impresión:
Examen sin evidencia de diseminación secundaria en el tórax.